Tomografía computada de tórax
Descripción de hallazgos: Árbol traqueo bronquial principal permeable.. Atelectasia pasiva parcial de ambos lóbulos inferiores y del segmento medial del lóbulo medio. Nódulo de 20 mm en el segmento posterior del lóbulo superior derecho con incurvación de los vasos y bronquios adyacentes, asociado a discreto engrosamiento pleural a este nivel. Leve enfisema centrolobulillar. Leve a moderado derrame pleural bilateral. Placas pleurales parcialmente calcificadas en la región anterior, posterior y caras diafragmáticas de ambos hemitórax. Condensación y atelectasia en los lóbulos inferiores asociado al derrame. Algunas opacidades en vidrio esmerilado en lóbulo medio y en el segmento anterior del lóbulo superior derecho, de aspecto inespecífico. Aumento de tamaño cardíaco. Calcificaciones en plano valvular aórtico y mitral. Pequeño engrosamiento nodular en la válvula aórtica. Pericardio sin alteraciones. Marcapaso desfibrilador con electrodos de estimulación en aurícula y ventrículo derecho. Vasos mediastínicos de trayecto conservado. Extensa ateromatosis aorto - coronaria y de vasos supraaórticos. Aumento de calibre de la arteria pulmonar, mide hasta 38 mm. Linfonodos mediastínicos de calibre conservado. Cambios degenerativos de columna dorsal. No se observan lesiones óseas traumáticas ni sustitutivas en el esqueleto torácico. Aumento de volumen y de densidad de las partes blandas de la pared torácica izquierda. No se observan colecciones.
Impresión: Cardiomegalia. Engrosamiento nodular de la válvula aórtica. ¿vegetación? Aumento de calibre de arteria pulmonar, sugerente de hipertensión pulmonar. Leve a moderado derrame pleural bilateral, asociado a atelectasia pasiva parcial de ambos lóbulos inferiores. Placas pleurales parcialmente calcificadas bilaterales, compatibles con enfermedad pleural por asbesto. Leve enfisema centrolobulillar. Nódulo pulmonar derecho que puede corresponder a una lesión neoplásica o inflamatoria. Controlar. Aterosclerosis aórtica y coronaria. Cambios inflamatorios en la pared torácica izquierda.